DESCRIPCIÓN DE HALLAZGOS: Examen técnicamente adecuado, no se observa defectos de llene en el árbol arterial pulmonar compatibles con trombos. El tronco de la arteria pulmonar mide 26 mm de diámetro. Cámaras cardiacas de tamaño conservado, con relación VD/VI < 1 Mínima ateromatosis cálcica aórtica. Catéteres venosos de inserción periférica derecho e izquierdo, con extremos distales en vena cava superior. Adenopatías subcarinales, hiliares y paratraqueal inferior derecha de similar tamaño, hasta 14 mm. Superficies pleurales y pericardio sin alteraciones. Árbol traqueo-bronquial principal permeable, con moderada cantidad de secreciones en tercio inferior traqueal y bronquio fuente derecho. Tubo traqueal en bronquio fuente izquierdo. El compromiso pulmonar bilateral de similar extensión, pero el vidrio esmerilado ha sido reemplazado en gran parte por focos de condensación, que se distribuyen en la periferia, algunas con respeto subpleural, sin dilatación bronquial. Esqueleto torácico sin lesiones de aspecto agresivo. Sonda enteral con extremo distal a nivel infradiafragmático.
IMPRESIÓN DIAGNÓSTICA: Examen sin evidencia de tromboembolismo pulmonar. Intubación monobronquial izquierda. Progresión del compromiso pulmonar multifocal, con predominio de condensaciones y algunos signos que pueden sugerir organización. Resto del estudio sin variaciones significativas.